Tomografía computada de tórax

Hallazgos:
Árbol tráqueo-bronquial principal permeable. Pulmones hipoinsuflados, con atelectasia parcial de los lóbulos inferiores y pequeño foco de condensación en el segmento basal anterior del inferior derecho. Derrame pleural laminar derecho. No se observa neumotórax. Grandes vasos mediastínicos de trayecto y calibre normales. Corazón de tamaño normal. Calcificaciones en arterias coronarias. Linfonodos mediastínicos de tamaño normal.

Impresión:
Derrame pleural laminar derecho. Bandas atelectasicas y pequeño foco de condensación basal derecho. Ateromatosis cálcica de arterias coronarias.